HALLAZGOS:
Tráquea y bronquios permeables. No se observan focos de condensación ni nódulos sospechosos. Superficies pleurales normales, sin engrosamientos o derrame. Aorta torácica y arteria pulmonar de calibre conservado. Corazón de tamaño normal. No se observan adenopatías hiliares o mediastínicas. Pequeño nódulo tiroideo derecho de 9 mm. Foco de esclerosis único en el cuerpo vertebral de T8, redondeado, de contornos bien definidos, que no contacta la cortical.

IMPRESIÓN:
Foco esclerótico en el cuerpo vertebral de de T8 de aspecto no agresivo.